Tomografía computada de tórax
Descripción de hallazgos: El examen confirma la presencia de numerosas adenopatías axilares bilaterales, cervicales bajas, en mediastino compartimentos paratraqueal, subcarinal, ambos hilios pulmonares. Se observa hiperplasia tímica difusa. Corazón, aorta torácica y arteria pulmonar de calibres normales. Placas pleurales parcialmente calcificadas en la superficie diafragmática bilateral, y región anterior del hemitórax izquierdo. Tráquea y ambos bronquios principales permeables. Pulmones bien insuflados, sin áreas de condensación. Enfisema leve de predominio paraseptal. Finas opacidades centrolobulillares de patrón en árbol en brote en el lóbulo inferior izquierdo. Vía aérea central permeable, algunas secreciones adosadas a la pared de la tráquea. Imágenes de impactación mucosa bronquial bilaterales. No observo nódulos pulmonares sospechosos.
Impresión: Poliadenopatías cervicales inferiores axilares, mediastínicas e hiliares. Hiperplasia tímica. Focos de bronquiolitis en el lóbulo inferior izquierdo. Placas pleurales calcificadas, compatibles con enfermedad pleural benigna por exposición al asbesto.